Hallazgos:
Examen técnicamente adecuado, con buena opacificación de la arteria pulmonar y sus ramas. No se observan defectos de llene en el árbol arterial pulmonar compatibles con trombos. Tronco de la arteria pulmonar de 25 mm de diámetro. Cámaras cardiacas de tamaño conservado, con relación VD/VI < 1. Grandes vasos mediastínicos de trayecto y calibre normales. Ateromatosis parcialmente calcificada aórtica y de vasos supraaórticos, destacando algunas placas ulceradas en la aorta descendente. No se observan linfonodos mediastínicos aumentados de tamaño. Superficies pleurales y pericardio sin alteraciones evidentes. Árbol traqueo-bronquial principal permeable. Pulmones sin imágenes de condensación. Bandas parenquimatosas retráctiles, en el segmento posterior del LSD y en el segmento superior del LID. Las del lóbulo superior derecho toman morfología nodular con bordes de baja densidad. Mínimo enfisema centrolobulillar de predominio en lóbulos superiores. Cambios degenerativos la columna dorsal. Nódulo tiroideo hipodenso derecho de 13 mm. Sonda enteral avanzada en el abdomen.

Impresión:
Examen sin evidencias de tromboembolismo pulmonar. Opacidades nodulares asociadas a bandas parenquimatosas retráctiles del lóbulo superior derecho. Se sugiere controlar ya que no se puede certificar su naturaleza por este método. Mínimo enfisema pulmonar. Ateromatosis aórtica y de vasos supraaórticos, con placas de aspecto ulcerado en la aorta descendente. Nódulo tiroideo derecho.